INFORME DE TC DE TÓRAX

HALLAZGOS:
Persiste patrón de condensaciones multifocales, con algunas áreas en vidrio esmerilado y bronquiectasias. Algunas de estas alteraciones presentan discreta disminución con respecto a examen del 18 de agosto del 2012. Árbol tráqueo-bronquial principal permeable. Grandes vasos mediastínicos de trayecto y calibre normal. No se observa derrame pleural. Adenopatias paratraqueales y subcarinales de hasta 27 mm en su eje menor. Corazón de tamaño normal.

IMPRESIÓN:
Adenopatías mediastínicas asociadas a un patrón de condensación multifocal de larga evolución. Descartar síndrome linfoproliferativo. La resolución parcial de focos de ocupación del espacio aéreo, posiblemente corresponde a un cuadro infeccioso sobreagregado. Bronquiectasias bilaterales.